Descripción de hallazgos:
Arbol tráqueo bronquial principal permeable. Fracturas costales derechas desde la tercera a decima primera costillas, no desplazadas, con signos de consolidación. Fracturas costales izquierdas desde la segunda a la décima primera costilla, con signos de consolidación. Desde la cuarta a séptima costilla no se encuentran alineadas que genera un desplazamiento intratorácico de la pleura subyacente. Secuela lineal de laceración pulmonar en língula izquierda, sin cambios respecto al examen previo. Se mantiene la atelectasia subsegmentaria de lóbulo medio, língula y lóbulo inferior izquierdo. Leve disminución de las opacidades en vidrio esmerilado, descritas en examen previo. Pericardio sin alteraciones. Corazón de tamaño normal. Grandes vasos mediastínicos de trayecto y calibre normal. Calcificación parietal de la aorta y vasos supraaórticos. Dilatación aneurismática de la aorta abdominal infrarrenal cuyo diámetro es de 50 mm. No se observan linfonodos mediastínicos aumentados de tamaño. Litiasis de la vesícula biliar. Riñón izquierdo disminuido de tamaño. Espondilosis de la columna dorsal. Fracturas flexo compresivas no recientes de cuerpos T12 y L2.

Impresión:
Múltiples fracturas costales bilaterales, algunas de ellas no alineadas, con signos de consolidación. Secuela de laceración pulmonar en la língula. Disminución de las opacidades de vidrio esmerilado, que corresponderían a proceso inflamatorio en resolución. Dilatación aneurismática de la aorta abdominal infrarrenal que se sugiere estudiar dirigidamente. Ateromatosis aórtica y vasos supraaórticos. Colelitiasis. Riñón izquierdo disminuido de tamaño.